Hallazgos:
Árbol traqueobronquial principal permeable, con tubo endotraqueal bien posicionado. Grandes vasos mediastínicos de trayecto y calibre normal. Condensación en ambos lóbulos inferiores, mayor a izquierda, asociado a leve derrame pleural bilateral, distribuido en forma gravitatorio dependiente y sin evidencia de loculación en este estudio no contrastado. No se observa linfonodos mediastínicos aumentados de tamaño. Linfonodos parcialmente calcificados subcarinales. Corazón de tamaño normal. Vía venosa subclavia derecha con extremo distal en aurícula derecha. Ateromatosis cálcica de la aorta. Sonda enteral visible hasta duodeno en este examen. Aumento de tamaño y densidad heterogénea de la tiroides, con perdida de la definición de sus contornos.

Impresión diagnóstica:
Condensación de ambos lóbulos inferiores asociada a leve derrame pleural bilateral. Alteracion difusa de glándula tiroides, se sugiere caracterizar con ultrasonido. Ateromatosis cálcica aórtica.